Informe de TC de tórax

Hallazgos:
Árbol tráqueo-bronquial principal permeable. Focos de relleno alveolar en la periferia del lóbulo inferior y, en menor medida, del lóbulo superior a izquierda. Moderado neumotórax izquierdo. No se observa neumotórax a derecha Leve derrame pleural izquierdo de baja densidad. Grandes vasos mediastínicos de trayecto y calibre normales. Corazón de tamaño normal. No se observa linfonodos mediastínicos aumentados de tamaño. Fracturas costales completas dobles de las costillas desde la 5° a la 10° a izquierda, con rasgo no desplazado hacia medial, con cabalgamiento de las fractura laterales de las costillas 5° a 8° y conminución de las costillas 9ª y 10ª. Fracturas costales consolidadas a derecha. Moderado enfisema de partes blandas de la pared torácica a izquierda. Aplastamiento vertebral a nivel de D7, de aspecto no reciente y leve disminución de altura de D6. Fragmento óseo corticado de 33 mm en las partes blandas de la pared torácica lateral derecha. Alteración de la densidad de cuerpos vertebrales dorsales medios, inespecífica. Pequeña hernia hiatal por deslizamiento.

Impresión:
Focos de relleno alveolar izquierdos compatibles con focos contusos-hemorrágicos pulmonares. Moderado neumotórax izquierdo asociado a fracturas costales dobles múltiples ipsilaterales, algunas desplazadas y conminutas, compatibles con tórax volante. Leve derrame pleural izquierdo. Moderado enfisema de partes blandas de la pared torácica a izquierda. Aplastamiento vertebral de D7 y fracturas costales derechas de aspecto no reciente.